Tomografía computada de tórax
Descripción de hallazgos: Arbol traqueobronquial permeable. Traqueocele paratraqueal posterior derecho de 21 mm de diámetro, que se comunica con la tráquea. Grandes vasos mediastínicos sin cambios. Enfermedad pulmonar difusa caracterizada por opacidades reticulares intralobulillares, de distribución periférica y peribroncovascular sin predominancia en las bases, asociado a bronquiolectasias por tracción. Algunas opacidades pulmonares nodulares sólidas, bien definidas, menores a 4 mm, sin cambios. Adenopatías mediastínicas calcificadas subcarinales e hiliares izquierdas. No se observa derrame pleural. Ascenso del hemidiafragma derecho. Tamaño cardíaco normal. Placas calcificadas en arterias coronarias izquierda y derecha. Aorta toráxica descendente con placa calcificada.
Impresión: Enfermedad pulmonar intersticial difusa fibrosante, sin cambios significativos. Ateromatosis calcificada de arterias coronarias y de la aorta descendente